Informe de TC de tórax
Descripción de hallazgos: Árbol traqueo-bronquial principal permeable. No se identifican imágenes de condensación ni nódulos. Pequeñas áreas de atenuación en vidrio esmerilado y atelectasias subsegmentarias en segmentos basales posteriores, probablemente hipoventilatorias. Superficies pleurales y pericardio sin alteraciones. Corazón de tamaño aumentado por dilatación del VI (58 mm), también hay leve dilatación de la aurícula izquierda. Grandes vasos mediastínicos de trayecto y calibre normales. No se observan linfonodos mediastínicos aumentados de tamaño. Acuñamiento leve de cuerpos vertebrales dorsales medios e inferiores. Lesión hipodensa en el cuerpo vertebral T7, de márgenes bien definidos, inespecífica.
Impresión: Sin evidencia de diseminación secundaria. Leve dilatación de cámaras cardíacas izquierdas.